INFORME DE TC DE TÓRAX

HALLAZGOS:
Tráquea y bronquios fuentes permeables. Masa pulmonar en el segmento apicoposterior de lóbulo superior izquierdo, con realce heterogéneo, que abomba la cisura mayor, mide aproximadamente 55 x 39 x 48 mm, se extiende hasta el hilio pulmonar izquierdo a aproximadamente 4 cm de la carina, determinando disminución de calibre del bronquio lobar superior hasta amputación del bronquio para el segmento apicoposterior . Engrosamiento del intersticio axial y periférico, bilateral, mayor en lóbulos inferiores. Derrame pleural leve bilateral, mayor a izquierda. Grandes vasos del mediastino permeables, con placas de ateroma calcificadas parietales aórticas y en troncos supraaórticos. Corazón, con discreto aumento de tamaño de la aurícula izquierda. No se observa derrame pericárdico. Calcificaciones coronarias. Linfonodos mediastínicos menores de 10 mm. Estructuras vasculares dilatadas y tortuosas alrededor del esófago distal, compatibles con várices. Tiroides disminuida de tamaño, heterogénea, con nódulos calcificados. Secuelas de fracturas costales anteriores derechas. Tenues focos escleróticos nodulares en vértebras dorsales inferiores, inespecíficos. Aumento de densidad del tejido adiposo subcutáneo de la pared torácica, compatible con edema.

IMPRESIÓN DIAGNÓSTICA:
Masa del lóbulo superior izquierdo que puede ser de origen neoplásico. Signos de edema intersticial. Leve derrame pleural bilateral. Ateromatosis aortocoronaria.